Informe de TC de tórax
Hallazgos: Vía aérea principal permeable. No se observa imágenes de condensación. Nódulo pulmonar sólido de 19 mm en el segmento basal ántero-medial del lóbulo inferior izquierdo, de contorno lobulado, con finas espículas. En estudio con contraste dinámico presenta un realce mayor a 15 UH a los 2 minutos tras la inyección de medio de contraste. No se observa derrame pleural ni neumotórax. Grandes vasos mediastínicos de calibre conservado. Corazón de tamaño normal. Linfonodos mediastínicos de hasta 9 mm. Linfonodo paracardiaco derecho de 5 mm. Pequeña hernia diafragmática posterior derecha con contenido adiposo.
Impresión diagnóstica: Nódulo sólido pulmonar izquierdo con alta sospecha de malignidad.